Descripción de hallazgos: Examen técnicamente inadecuado, con poca opacificación segmentarias basales. Impresiona haber aparecido debe han aparecido defectos de llene centrales para ramas para los segmentos basales medial, posterior y lateral del lóbulo inferior derecho. Defecto de llene en la rama para segmento lateral de del lóbulo medio, presente en el estudio previo. Dudosos defectos de llene en el en la rama para los segmentos basales posterior y lateral del lóbulo inferior izquierdo. Dilatación del tronco de la arteria pulmonar y sus ramas principales, mide 36 mm de diámetro a nivel de la bifurcación, sin cambios significativos. Dilatación del VD, con una relación VD/VI mayor a 1 y rectificación del septo. Calcificación del anillo mitral y de vasos coronarios, sin cambios. Restantes grandes vasos mediastínicos de calibre normal. Calcificaciones parietales del arco aórtico y vasos supraaórticos. Mínimo derrame pleural bilateral, de similar cuantía. Extensa panalización periférica bilateral, de predominio basal, asociada a bronquiectasias por tracción, de similar extensión. No se observan linfonodos mediastínicos ni hiliares aumentadas de tamaño. Esqueleto torácico sin lesiones de aspecto agresivo. Acuñamiento de cuerpo vertebral L1, sin cambios. Cambios degenerativos dorsales. Pequeña hernia hiatal.
Impresión diagnóstica: Signos de tromboembolismo pulmonar agudo segmentario basal derecho, con signos de sobrecarga ventricular derecha. Signos de hipertensión pulmonar, sin cambios. Enfermedad pulmonar difusa fibrosante con patrón TVP, sin signos de progresión. Resto sin cambios significativos.